Informe de TC de tórax

Descripción de hallazgos:
Árbol traqueobronquial principal permeable. Imagen sugerente de secreción en pared izquierda de tráquea cervical. Traqueocele cervical derecho. Pulmones adecuadamente insuflados, sin imágenes de condensación. Nódulo en vidrio esmerilado de 7 mm de diámetro en segmento anterior del lóbulo superior izquierdo (imagen 81). Superficies pleurales y pericardio sin alteraciones. Corazón de tamaño normal. Grandes vasos mediastínicos de trayecto y calibre normales. Adenopatía hiliar derecha de 10 mm. No se observa linfonodos mediastínicos aumentados de tamaño. Esqueleto torácico sin lesiones.

Impresión diagnóstica:
Nódulo en vidrio esmerilado de naturaleza indeterminada. Adenopatía hiliar derecha.